TC de tórax

Hallazgos:
Árbol traqueo-bronquial principal permeable. No se observa imágenes de condensación ni nódulos mayores de 4 mm. Atelectasias basales izquierdas. Superficies pleurales y pericardio sin alteraciones. Corazón y grandes vasos mediastínicos sin variaciones. Persisten linfonodos retrocrurales y supraclaviculares estables en tamaño. Esqueleto torácico sin lesiones traumáticas ni infiltrativas evidentes. Catéter con reservorio en región supraclavicular izquierda, con extremo distal en VCS. Nódulos tiroideos sin cambios.

Impresión:
Examen sin cambios significativos.